INFORME DE TC DE TÓRAX
DESCRIPCIÓN DE HALLAZGOS: Examen técnicamente adecuado, con buena opacificación de la arteria pulmonar y sus ramas. Numerosos defectos de llene central en el árbol arterial pulmonar con origen en ramas principales derecha e izquierda, con extensión hacia ramas lobares, segmentarias y subsegmentarias bilaterales, observándose dilatación vascular y escasa permeabilidad distal. Dilatación del tronco de la arteria pulmonar de hasta 45 mm. Dilatación ventricular derecha, con relación VD /VI mayor de 1. Calcificaciones en vasos coronarios. Aorta de calibre y trayecto conservados, presenta tenues placas calcificadas en segmento abdominal. No se observa linfonodos mediastínicos aumentados de tamaño. Superficies pleurales y pericardio sin alteraciones. Árbol tráqueo-bronquial principal permeable. Evaluación del parénquima pulmonar limitada por hipoinsuflación y artefacto de movimiento. En este contexto se identifica una condensación basal póstero-lateral izquierda, de morfología en cuña y con base pleural. Algunas opacidades bibasales en porciones declives, posiblemente hipoventilatorios. Esqueleto torácico sin lesiones de aspecto agresivo evidentes.
IMPRESIÓN: Tromboembolismo pulmonar central bilateral y de ramas lobares, segmentarias y subsegmentarias de aspecto agudo, con alta carga embólica y signos de sobrecarga ventricular derecha. Dilatación del tronco la arteria pulmonar Pequeño foco de condensación basal izquierdo, que dado su morfología pudiera corresponder a un infarto pulmonar. Ateromatosis de vasos coronarios.